HALLAZGOS:
Se logra adecuada opacificación de la arteria pulmonar y sus ramas principales, identificando algunos defectos de llene central que comprometen p.ej. las ramas para el segmento medial del lóbulo medio, segmento basal posterior del lóbulo inferior derecho y segmento anterior del lóbulo superior izquierdo. Tronco de la arteria pulmonar de 29 mm. Aorta torácica de calibre normal en todos sus segmentos. Corazón de tamaño normal, con relación adecuada de las cámaras ventriculares. Pericardio fino, sin derrame. No se aprecia derrame pleural. Vía aérea central principal permeable. Múltiples focos de condensación bilaterales que comprometen todos los lóbulos pulmonares y algunas opacidades en vidrio esmerilado, de distribución predominante periférica y otros peribronquiales. Adenopatía paraaórtica e hiliares izquierdas de hasta 11 mm e hiliares derechas de hasta 14 mm. Esqueleto torácico sin lesiones agresivas evidentes.

IMPRESIÓN:
Tromboembolismo pulmonar agudo de ramas segmentarias bilaterales, sin signos de sobrecarga ventricular derecha. Hallazgos en parénquima pulmonar compatibles con neumonía COVID 19. Adenopatías hiliares y en mediastino, posiblemente reactivas.